Hallazgos:
Vía aérea central permeable. Enfisema pulmonar centrolobulillar moderado y paraseptal substancial estable. No se identifica focos de condensación ni nódulos sospechosos. Superficies pleurales sin alteraciones. Corazón de tamaño normal. No se observa derrame pericárdico. Calcificaciones en el territorio distal de la arteria descendente posterior. Dilatación y calcificaciones parietales de la porción sinusal de la aorta ascendente, sin cambios. Restantes grandes vasos mediastínicos de calibre normal. Ateromatosis aórtica. No se observa linfonodos mediastínicos aumentados de tamaño. Reservorio de quimioterapia en región pectoral derecha, con extremo de catéter en vena cava superior. Pequeño nódulo tiroideo hipodenso izquierdo, sin cambios. Esqueleto torácico sin lesiones de aspecto agresivo. Cambios degenerativos de columna dorsal y cervical baja.

Impresión:
Sin evidencia de diseminación torácica. Resto del estudio sin cambios significativos que consignar.